Informe de TC de tórax

Hallazgos:
Árbol traqueo-bronquial principal permeable, con escasa secreción en el aspecto anterior de la tráquea. No se observa imágenes de condensación. Nódulo sólido subpleural de 4 mm en el segmento lateral del lóbulo medio (imagen 89), con aspecto de linfonodo intrapulmonar. No se observa lesiones nodulares de carácter sospechoso. Superficies pleurales y pericardio sin alteraciones. El esternón contacta el saco pericárdico a nivel de la unión esterno-xifoidea. Corazón impresiona aumentado de tamaño a expensas de cámaras izquierdas. Calcificaciones en el plano valvular aórtico. El score de calcio de la válvula aórtica es de 1200,6 UA. Grandes vasos mediastínicos de trayecto y calibre normales. Mínima ateromatosis calcificada aórtica. En particular, la aorta ascendente no muestra placas calcificadas. No se observan linfonodos mediastínicos mayores de 10 mm. Pequeño linfonodo de 4 mm de la cadena mamaria izquierda, inespecífico. Esqueleto torácico sin lesiones traumáticas ni destructivas

Impresión:
Cardiomegalia a expensas de cámaras izquierdas. Signos de valvulopatía aórtica. Mínima ateromatosis aórtica.